Tomografía computada de tórax

Hallazgos:
Vía aérea principal permeable. Se identifican algunos focos de vidrio esmerilado mal delimitados de distribución periférica en ambos lóbulos superiores, mayor a izquierda. Atelectasias subsegmentarias bibasales. No identifico nódulos sospechosos. Leve derrame pleural derecho, sin signos de loculación. Corazón de tamaño normal. No se identifica derrame pericárdico significativo. Grandes vasos mediastínicos de trayecto y calibre normal. Como variante anatómica se identifica cisura accesoria para vena ácigos. Linfonodo en el tejido adiposo epipericardico levemente aumentado de tamaño. No se observan otros linfonodos mediastínicos aumentados de tamaño. No se identifican lesiones óseas traumáticas ni destructivas. Catéter venoso central de inserción periférica derecho con extremo distal en vena cava superior. Implantes mamarios bilaterales.

Impresión:
Focos de vidrio esmerilado periféricos en ambos lóbulos superiores, que puede corresponder a una neumonia viral. Leve derrame pleural derecho.